TC DE TÓRAX
HALLAZGOS: Examen limitado por artefacto de movimiento y adquisición en espiración. Tronco de la arteria pulmonar de calibre normal. No se observa defectos de llene sugerentes de trombos de la circulación arterial pulmonar. Corazón de tamaño conservado, con una relación VD - VI menor de 1. Calcificaciones en arterias coronarias. Moderado derrame pericárdico. Aorta torácica permeable y de calibre conservado con placas de ateromas mixtas parietales y en troncos supraaórticos. No se observa imágenes parietales densas ni flap de disección. Troncos supraaórticos permeables. Linfonodos mediastínicos prevasculares, paratraqueales superiores e inferiores y subcarinales de hasta 10 mm. En el mediastino posterior, por detrás y a la derecha del esófago, se identifica una imagen tubular arrosariada, con realce periférico y densidad central menor de 20 UH, que se extiende aproximadamente desde el arco aórtico hasta el nivel prehiatal. Linfonodos retrocrurales bilaterales de hasta 21 mm. Derrame pleural bilateral leve, mayor a derecha. Vía aérea principal permeable. Atelectasia parcial de los lóbulos inferiores y língula, mayor en el lóbulo inferior derecho. Disminución de altura del cuerpo vertebral L2.
IMPRESIÓN DIAGNÓSTICA: Ateromatosis aortocoronaria y de troncos supraaórticos. Derrame pleural bilateral mayor a derecha. Moderado derrame pericárdico. Adenopatías mediastínicas. Los hallazgos descritos a nivel del mediastino posterior, pueden corresponder a adenopatías necróticas o a conducto torácico dilatado.